Tomografía computada de tórax

Hallazgos:
Árbol traqueo-bronquial principal permeable. Focos de condensación que comprometen los segmentos basales de ambos lóbulos inferiores, segmento posterior de lóbulo superior derecho y língula, y focos peribronquiales más pequeños en ambos vértices pulmonares. Respecto de radiografías recientes hay progresión franca. No se demostró lesiones pulmonares cavitadas. Leve derrame pleural bilateral, mayor izquierdo. Pericardio sin alteraciones. Grandes vasos mediastínicos de trayecto y calibre normales. No se observan linfonodos mediastínicos aumentados de tamaño. Esqueleto torácico sin lesiones destructivas. Pequeño foco de enostosis de la cabeza humeral izquierda. Cambios degenerativos en columna dorsal. Las imágenes de abdomen superior muestran Hígado aumentado de tamaño levemente nodular e hipertrofia del lóbulo caudado. Esplenomegalia. Sobre distensión vesicular.

Impresión:
Patrón de consolidación multifocal, que han progresado respecto a radiografías de días previos. Derrame pleural bilateral leve mayor a izquierda. Signos de daño hepático crónico y esplenomegalia. Sobre distensión vesicular que pudiera estar en contexto de ayuno.